HALLAZGOS:
Examen con artefacto de movimiento. Árbol traqueo-bronquial principal permeable. Leve dilatación bronquiectásica cilíndrica en los segmentarios y distales de lóbulos inferiores. Pequeñas bandas lineales gruesas parenquimatosas, en ambos ápices pulmonares, impresionan de aspecto secuelar. Nódulo sólido pulmonar en el segmento superior del lóbulo inferior derecho, mide 5 mm (imagen 128), de bordes bien definidos. No se observan otros nódulos mayores a 4 mm. Superficies pleurales y pericardio sin alteraciones. Corazón de tamaño normal. Grandes vasos mediastínicos de trayecto y calibre normales. Ateromatosis cálcica parietal en aorta descendente. No se observan linfonodos mediastínicos aumentados de tamaño. Esqueleto torácico sin lesiones traumáticas ni infiltrativas evidentes. Se identifica glándula tiroides aumentada de tamaño, con dos nódulos de mayor tamaño a izquierda, heterogéneo, con imágenes hipodensas.

IMPRESIÓN DIAGNÓSTICA:
Nódulo pulmonar de aspecto indeterminado. Nódulos sólidos tiroideos, se sugiere caracterizar con ultrasonido. Ateromatosis aortica. Bronquiectasias en lóbulos inferiores.